TC de tórax
Hallazgos: Árbol traqueo-bronquial principal permeable. Leve engrosamiento difuso de las paredes bronquiales Áreas parcheadas difusas de vidrio esmerilado de predominio periférico y basal, algunas de ellas condensantes, mayor hacia las bases. Atelectasias subsegmentaria en ambos lóbulos inferiores. Escasa cantidad de enfisema centroacinar bilateral. No se identifican nódulos sospechosos. Superficies pleurales y pericardio sin alteraciones. Corazón de tamaño normal. Grandes vasos mediastínicos de trayecto y calibre normales. Ateromatosis aórtica y de vasos supraaórticos. Adenopatías paratraqueales derechas y prevasculares de hasta 15 mm. Esqueleto torácico sin lesiones de aspecto agresivo. Nódulo tiroideo izquierdo hipodenso de 18 mm.
Impresión diagnóstica: Focos de aumento de la densidad de distribución periférica, hallazgo considerado típico para neumonía COVID19. Leve enfisema pulmonar. Adenopatías mediastínicas inespecíficas. Ateromatosis aórtica y de vasos supraaórticos. Nódulo tiroideo izquierdo.